TC de tórax

Hallazgos:
Dilatación del esófago torácico, sin cambios. Persiste tenue patrón en mosaico bilateral con área de vidrio esmerilado y algunos lobulillos de atrapamiento aéreo. No se observan signos de fibrosis. Banda atelectásica en el segmento lingular inferior. No se visualizan los nódulos y las opacidades en vidrio esmerilado descritos previamente. No se observa condensaciones, derrame pleural ni neumotórax. Linfonodo redondeado axilar izquierdo, de 8 mm, sin cambios. No se observa linfonodos mediastínicos mayores de 10 mm. Corazón de tamaño normal. Sin derrame pleural. Grandes vasos mediastínicos de trayecto y calibre conservado. El tronco de la arteria pulmonar mide 27 mm. Ateromatosis calcificada en aorta y vasos supraaórticos. Esqueleto torácico sin lesiones traumáticas ni infiltrativas. Discopatía degenerativa de columna vertebral. Aumento de tamaño de la glándula tiroides.

Impresión diagnóstica:
Patrón en mosaico pulmonar bilateral, con vidrio esmerilado y leve atrapamiento aéreo, posiblemente en contexto de colagenopatía. Ateromatosis aórtica y de vasos supraaórticos.